TC de tórax
Descripción de hallazgos: Tráquea y bronquios principales permeables. Opacidades parenquimatosas que distorsionan levemente el parénquima pulmonar, asociadas a bronquiectasias por tracción, en los segmentos apical y posterior del lóbulo superior derecho, de aspecto cicatricial. Atelectasias subsegmentarias basales izquierdas. No se observan focos de condensación ni nódulos pulmonares de aspecto sospechoso. Superficies pleurales sin alteraciones. Corazón de tamaño normal, no se identifica derrame pericárdico. Gruesas calcificaciones coronarias. La válvula aórtica muestra calcificación severa de los velos, las comisuras y calcificación moderada del anillo. Se aprecia dilatación de la raíz aórtica, en este estudio no angiográfico mide aproximadamente 47 mm.. Aorta ascendente dilatada, mide hasta 45 mm de diámetro, sin calcificaciones significativas. La arteria pulmonar mide 26 mm de diamétro. Placas de ateroma calcificadas de predominio en el arco aórtico y aorta descendente. No hay contacto directo de estructuras cardiacas o grandes vasos con la tabla interna del esternón. No se observan linfonodos mediastínicos aumentados de tamaño. Esqueleto torácico sin lesiones traumáticas ni infiltrativas evidentes.
Impresión: Opacidades parenquimatosas de aspecto cicatricial en los segmentos apical y posterior del lóbulo superior derecho. Dilatación de la realiza y segmento tubular de aorta ascendente. Esclerosis cálcica avanzada de la válvula aórtica. Ateromatosis aortocoronaria.